DESCRIPCIÓN DE HALLAZGOS: Cuerpo extraño metalico intramuscular de 7 x 12 mm en dorso alto a derecha (proyectil). Árbol traqueo-bronquial principal permeable. Pulmón izquierdo con disminución de su volumen, asociado a atelectásias subsegmentarias en língula y engrosamiento de la cisura mayor izquierda. Ascenso del hemidiafragma izquierdo. Opacidad aplanada cisural derecha de 10 mm, asociada a engrosamientos densos del plano de pleura derecha, sin derrame. Pericardio sin alteraciones. Corazón de tamaño normal. Grandes vasos mediastínicos de trayecto y calibre normales. El tronco de la arteria pulmonar mide 26 mm. La raíz de la aorta mide 30 mm. Adenopatía subcarinal de 12 mm de aspecto inespecífico. Múltiples fracturas consolidadas y fusiones costales bilaterales.
IMPRESIÓN: Atelectasias retractiles en campo izquierdo, cicatrizales. Engrosamiento denso residual de pleura a derecha. Elevación hemidiafragma izquierdo, plantea parálisis. Fracturas costales consolidadas. Cuerpo extraño metálico dorsal.